TC de tórax

Hallazgos:
Árbol tráqueo-bronquial principal permeable. Pulmones bien insuflados, sin sombras de condensación. Nódulo de 8mm en el segmento apicoposterior del lóbulo superior izquierdo (previamente media 10mm). Nódulo subpleural de 5mm en la língula, sin cambios respecto a examen previo. Nódulo de 12mm en el segmento posterior basal del lóbulo inferior izquierdo (previamente 13mm). Nódulo poligonal de 6mm en el segmento lingular inferior, sin cambios. Nódulo de 2mm en el segmento anteromedial del lóbulo inferior izquierdo, sin cambios. Opacidades reticulares en lóbulo superior derecho, sin cambios respecto a examen previo. Disminución de tamaño de adenopatía paraortica descrita en examen previo (de 18 a 14 mm). No se observa dilatación del tronco de la arteria pulmonar en estudio actual. Aorta de calibre normal. No se observa derrame pleural. No se observa linfonodos mediastínicos aumentados de tamaño. Corazón de tamaño normal. Reservorio de quimioterapia en pared torácica superior izquierda.

Impresión:
Nódulos pulmonares estables en tamaño, excepto disminución de tamaño de nódulo apical. Disminución de tamaño de adenopatia mediastínica. Opacidades reticulares probablemente secuelas actínicas, sin cambios.